Hallazgos:
Tráquea y bronquios principales permeables. Escasas imágenes de impactación mucosa en bronquios distales del lóbulo superior derecho. Bronquiectasias cilíndricas en segmento basal posterior del lóbulo inferior derecho, sin cambios. No se identifica imagen de condensación ni nódulos sospechosos. Opacidad en banda de aspecto cicatricial en segmento posterior del lóbulo superior derecho y banda atelectásica en segmento basal posterior del lóbulo inferior izquierdo, sin variaciones significativas. Superficie pleural y pericardio sin alteraciones. Vena yugular izquierda de menor calibre e interrupción del tronco braquiocefálico izquierdo, como signos de trombosis antigua. Repermeabilización por colaterales en mediastino y varices esofágicas en su tercio superior. Aorta de calibre y trayecto conservados. Escasas calcificaciones en aorta. Tronco de la arteria pulmonar de calibre normal. Corazón de tamaño normal. No se identifican adenopatías mediastínicas. Esqueleto torácico sin lesiones traumáticas ni infiltrativas evidentes. Hernia hiatal por deslizamiento con anastomosis esófago yeyunal ascendida el tórax, sin cambios significativos.

Impresión:
Examen sin evidencia de diseminación torácica de primario conocido. Leve ateromatosis aórtica. Hernia hiatal.